Descripción de hallazgos:
Examen técnicamente adecuado, con buena opacificación de la arteria pulmonar y sus ramas. Defectos de llene hipodensos parciales periféricos en ambas arterias pulmonares, compatibles con trombos, los que forman ángulos obtusos con las paredes de los vasos, y se asocia a calcificaciones periféricas en la arteria pulmonar derecha. El trombo derecho se extiende a la arteria lobar superior, determinando oclusión completa y menor calibre de ella y sus ramas y bandas o "telarañas" en la arteria para el lóbulo inferior derecho. A izquierda se observa bandas o "telarañas" y algunas calcificaciones en la arteria para lóbulo inferior izquierdo. Tronco de la arteria pulmonar dilatado, mide 47 mm de diámetro. Cardiomegalia global, con relación VD/VI < 1. Defecto de llene hipodenso en la región apical del VD de aproximadamente 24 mm, compatible con trombo. Calcificaciones en las arterias coronarias y válvula tricúspide. No se observa derrame pericárdico. Aorta ascendente de 47 mm de diámetro en este estudio no gatillado. Restantes grandes vasos mediastínicos de trayecto y calibre habitual. Ateromatosis calcificada aórtica. No se observan linfonodos mediastínicos aumentados de tamaño. Leve derrame pleural bilateral, algo mayor a izquierda. Árbol traqueo-bronquial principal permeable. Traqueocele posterolateral superior a derecha. Tenues áreas de vidrio esmerilado parcheadas bilaterales, con aspecto en mosaico, asociado a menor calibre vascular en las regiones de menor atenuación. Leve engrosamiento septal liso en ambos ápices pulmonares. No se observan focos de condensación ni nódulos pulmonares mayores de 5 mm. Esqueleto torácico sin lesiones de aspecto agresivo. Edema de las partes blandas de la pared toracoabdominal.

Impresión diagnóstica:
Tromboembolismo pulmonar parcialmente oclusivo de arterias pulmonares principales bilateral. Signos de hipertensión pulmonar, caracterizado por dilatación del tronco de la arteria pulmonar y sus ramas y mosaico de perfusión. Cardiomegalia global, con trombo intracavitario en ventrículo derecho. Dilatación de la aorta ascendente. Ateromatosis aortocoronaria. Derrame pleural bilateral leve.